Descripción de hallazgos: Tráquea y bronquios permeables. Leve engrosamiento bronquial bilateral. Cambios cicatriciales en la regiones posteriores y superiores de los lóbulos superiores, mayor a derecha con bronquiectasias asociadas, cicatricial. Opacidades lineales residuales bilaterales. No se observan focos de condensación o nódulos sospechosos. Tenues áreas de menor atenuación pulmonar parcheadas, que pueden estar en contexto de cambios obstructivos de la vía aérea. No se observa derrame pleural. Aorta torácica y arteria pulmonar de calibre conservado. Placas de calcio la pared aórtica y arterias coronarias. Corazón de tamaño normal. No se observan adenopatías hiliares o mediastínicas. Hernias diafragmáticas posteriores con contenido adiposo. Estructura ósea sin lesiones destructivas o infiltrativas.
Impresión: Cambios cicatriciales apicales bilaterales. Tenue patrón de atenuación en mosaico que puede estar en contexto de cambios obstructivos de la vía aérea. Aterosclerosis aórtica y coronaria.